Tomografía computada de tórax
Hallazgos: Árbol traqueo bronquial principal permeable. Pulmones sin focos de condensación. Persiste sin cambios la opacidad nodular con broncograma áereo, situada en el segmento apical del LSD, mide 15 mm (imagen 51). En la superficie pleural adyacente se observan opacidades lineales irregulares, nodulares y que leve vidrio esmerilado que también estaba presente en estudios previos Han aparecido nuevamente opacidades nodulares centrolobulillares y peribronquiales mal definidas, algunas con tenue vidrio esmerilado adyacente que se localizan en todos los segmentos pulmonares, predominando actualmente en el lóbulo inferior derecho. Superficies pleurales y pericardio sin alteraciones. Corazón de tamaño normal. Grandes vasos mediastínicos de trayecto y calibre normales. Placas ateromatosas calcificadas aorticas. No se observan linfonodos mediastínicos aumentados de tamaño. Esqueleto óseo torácico sin evidencias de lesión traumática ni destructiva.
Impresión: Control de nódulo pulmonar derecho, sin cambios respecto a estudio previo. Aparición de opacidades nodulares bilaterales, sugerentes de un compromiso inflamatorio - infeccioso.